TC de tórax

Hallazgos:
Árbol tráqueo-bronquial principal permeable. Grandes vasos mediastínicos de trayecto y calibre normal. Pulmones bien insuflados, sin imágenes de condensación. Los nódulo descrito en el segmento lateral del lóbulo medio, segmento basal lateral del LID y segmento posterior del LSD no se observa en este control. Persiste el nódulo paracisural menor, de 2 mm., sin cambios Han aparecido dos nódulos uno en el segmento basal del LII de 9mm y otro subpleural basal del segmento anteromedial del LII de 5,6mm., ambos con halo en vidrio esmerilado. No se observa derrame pleural. No se observa linfonodos mediastínicos aumentados de tamaño. Corazón de tamaño normal.

Impresión:
Han desaparecido 3 de los 4 nódulos descritos en estudio previo. Aparición de dos nódulos a izquierda de naturaleza indeterminada. Por el componente de vidrio esmerilado, posiblemente corresponden a focos inflamatorios / infecciosos.